Hallazgos:
Tráquea y bronquios principales permeables. Masa hiliar izquierda de 33 mm que probablemente corresponda a adenopatía. Desplaza estructuras vasculares y ocluye completamente el bronquio del lobulo superior izquierdo . Comprime el bronquio del lobulo inferior y particularmente el bronquio del segmento superior de este lobulo. Atelectasia del segmento lingular y segmento anterior del LSI, lo que provoca desplazamiento mediastínico ipsilateral. Numerosos nódulos pulmonares bilaterales, el mayor de 30 mm en el LII. No hay evidencia derrame pleural. Corazón aumentado de tamaño a expensas de cavidades izquierdas. Arteria pulmonar de calibre conservado. Aorta de calibre y trayecto normal, con placas de ateroma calcificadas en cayado. Vena cava superior y troncos vasculares supraaórticos permeables. Adenopatía subcarinal de 14 mm. No se identifican otras adenopatías mediastínicas. Extensos cambios postquirúrgicos de mastectomía izquierda. Alteración estructural ósea de la primera, segunda, tercer , cuarto y quinto arco costal izquierdo, así como clavicular ipsilateral.

Impresión:
Control Ca de mama. Masa hiliar izquierda que compromete estructuras vasculares del hilio pulmonar. Determina fenómenos atelectásicos pulmonares a izquierda . Nódulos pulmonares bilaterales mayor a izquierda, compatible con metástasis. Adenopatía subcarinal . Alteración estructural ósea en arcos costales izquierdos y clavicular ipsilateral que pueden corresponder a fenómenos actinicos .